Hallazgos: Árbol traqueobronquial principal permeable. No se observan focos de condensación ni nódulos sospechosos. Leve enfisema paraseptal y centrolobulillar de predominio postero-superior. Tenues densidades centrolobulillares distribuidas predominantemente en lóbulos superiores. Áreas de retículo intralobulillar asociado a bronquiolectasias de predominio en lóbulos inferiores y pericisurales. Atelectasias subsegmentarias basales izquierda. Corazón de tamaño normal. Grandes vasos mediastínicos de trayecto y calibre normales. Placas de ateroma calcificadas aórticas y coronarias. No se observan linfonodos mediastínicos aumentados de tamaño. Cambios degenerativos de la columna dorsal.
Impresión diagnóstica: Enfisema pulmonar leve con escasos elementos de fibrosis y bronquiolitis respiratoria asociada a hábito tabáquico. Ateromatosis cálcica aórtica y coronaria.